Hallazgos:
Vía aérea principal permeable, con secreciones en la tráquea y bronquios principales. No se observa focos de condensación ni nódulos pulmonares. Leve enfisema pulmonar paraseptal. Superficie pleural lisa, sin derrame. Grandes vasos mediastínicos de calibre normal. Calcificaciones parietales en la aorta descendente. Corazón de tamaño conservado. No se observa derrame pericárdico. Calcificaciones en arterias coronarias. No se observa adenopatías. Linfonodo paracardíaco derecho de 5 mm, inespecífico. Secuela de fracturas del sexto arco costal izquierdo. No se observa lesiones óseas destructivas.

Impresión:
Sin evidencias de diseminación secundaria. Leve enfisema pulmonar. Ateromatosis aortocoronaria.